Informe de TC de tórax

Hallazgos:
Tubo endotraqueal con extremo a 49 mm de la carina. Secreciones en la tráquea, en el bronquio principal derecho y bronquio intermedio. El resto del árbol traqueo bronquial principal se mantiene permeable. Extenso enfisema centrlobulillar y paraseptal comprometiendo todo el parénquima, más acentuado en lóbulos superiores. Actualmente se observa mínimo derrame pleural izquierdo. Persisten fenómenos atelectásicos bi basales. Pericardio sin alteraciones. Aorta con múltiples placas hipodensas, irregulares, parcialmente calcificadas. Dilatación de la aorta ascendente y descendente, con diámetros de hasta 42 mm y 48 mm respectivamente, sin cambios. Cardiomegalia a expensas de cámaras derechas, asociada a dilatación del tronco de la arteria pulmonar, el que mide 36 mm. Ateromatosis coronaria. No se observa linfonodos mediastínicos aumentados de tamaño. Vía venosa central derecha con extremo distal en vena cava superior, sin cambios. Se ha retirado la sonda enteral. Esqueleto torácico sin lesiones traumáticas ni destructivas.

Impresión:
Sin signos sugerentes de neumonia por aspiracion. Tapones mucosos en bronquio fuente y bronquio intermedio a derecha Mínimo derrame pleural izquierdo. Resto del estudio sin cambios relevantes.